Informe de TC de tórax

Hallazgos:
Pulmones poco insuflados y con artefacto de movimiento respiratorio. No han aparecido imágenes de condensación, nódulos pulmonares, derrame pleural o pericárdico ni adenopatías mediastínicas. Engrosamiento pleural con calcificación central del LII de aspecto no agresivo, sin cambios. Esqueleto torácico sin cambios. Estudio sin nuevos hallazgos que consignar.